INFORME DE TC DE TÓRAX
HALLAZGOS: Árbol traqueobronquial principal permeable. Mínimo enfisema paraseptal, estable. Bandas atelectásicas subsegmentarias en lóbulo medio, língula y en segmentos basales posteriores. Engrosamiento pleuro parenquimatoso biapical de aspecto cicatricial. Atenuación en vidrio esmerilado no homogénea tipo mosaico hacia los segmentos basales, sin cambios significativos respecto a estudios previos. La opacidad nodular en segmento anterior del lóbulo superior derecho (imagen 137), sin variaciones. No han aparecido nuevos nódulos. Nódulos calcificados derechos benignos. Superficies pleurales y pericardio sin alteraciones. Corazón de tamaño normal. Calcificaciones coronarias. Grandes vasos mediastínicos de trayecto y calibre normales. Placas calcificadas en aorta torácica y vasos supra aórticos. No se observan linfonodos mediastínicos, hiliares ni axilares aumentados de tamaño. Esqueleto torácico sin lesiones agresivas. Foco de enostosis en cuerpo vertebral de D5. Reservorio de quimioterapia región supra clavicular derecha con extremo distal de su catéter en vena cava superior.
IMPRESIÓN: Examen sin evidencia de diseminación torácica. Ateromatosis aortocoronaria y de vasos supraaórticos.